Informe de TC de tórax

Hallazgos:
Examen técnicamente limitado por artefactos de movimiento, adecuada opacificación de la arteria pulmonar y sus ramas segmentarias. Falta de opacificación de las ramas segmentarias para el lóbulo inferior izquierdo, con llene progresivo en fase más tardía, que impresiona corresponder a flujo lento. Tronco de la arteria pulmonar aumentado de calibre, mide 37 mm de diámetro. Cámaras cardiacas aumentadas de tamaño, de predominio derecho, con relación VD/VI > 1. Marcado reflujo del medio de contraste a vena cava y suprahepáticas. Restantes grandes vasos mediastínicos de calibre normal. Placas de ateroma calcificadas en arco aórtico y troncos supraaórticos, con placa de ateroma mixta en el origen de la arteria subclavia izquierda que determinan estenosis de aproximadamente un 50%. No se observan linfonodos mediastínicos aumentados de tamaño. Superficies pleurales y pericardio sin alteraciones. Árbol traqueo-bronquial principal permeable. Retículo subpleural e interlobulillar y áreas de vidrio esmerilado, asociado a bronquiectasias por tracción y algunas zonas panalización escasas, de predominio en los lóbulos inferiores, sin cambios. No se observan imágenes de condensación. Nódulo sólido de 6 mm en el segmento apicoposterior del lóbulo superior izquierdo (imagen 68), estable. Esqueleto torácico sin lesiones destructivas.

Impresión diagnóstica:
Examen sin evidencias de tromboembolismo pulmonar. Cardiomegalia de predominio de cavidades derechas, asociado a signos de hipertensión pulmonar, de mayor severidad respecto a estudio previo. Enfermedad pulmonar difusa fibrosante, estable respecto a estudio previo. Ateromatosis aortocoronaria y de troncos supraaórticos.